Hallazgos:
Se obtiene contraste adecuado de la arteria pulmonar y sus ramas hasta nivel segmentario. No se identifica defecto de llene sugerente de trombo. Tronco de la arteria pulmonar de calibre normal. Cardiomegalia leve. Relación VD/VI menor a 1. Densidades reticulares periféricas sugerente de fibrosis cortical en el pulmón izquierdo, posiblemente secuelas de neumonitis actínica.

Impresión diagnóstica:
Examen sin evidencia de tromboembolia pulmonar.